Informe de TC de tórax

Descripción de hallazgos:
Árbol traqueo-bronquial principal permeable. Secuelas de cirugía en lóbulo inferior derecho y lóbulo medio, con retracción parcial de la pleura adyacente. Vasos tortuosos del lóbulo inferior derecho. Bandas atelectásicas en segmento medial del lóbulo medio y segmento anterior del lóbulo superior izquierdo. No se observa imagen de condensación ni nódulos mayores de 5 mm. Superficiales pleurales y pericardio sin alteraciones. Corazón de tamaño normal. Grandes vasos mediastínicos de calibre y trayecto conservado. No se observan adenopatías mediastínicas. Pequeña hernia hiatal. Esqueleto torácico sin lesiones traumáticas, ni infiltrativas evidentes. Pequeños cálculos vesiculares.

Impresión:
Secuelas quirúrgicas en el lóbulo inferior derecho y lóbulo medio. Vasos tortuosos en el lóbulo inferior derecho que pueden estar en contexto de malformación arteriovenosa. Pequeña hernia hiatal